TC de tórax

Hallazgos:
Examen técnicamente adecuado, con buena opacificación de la arteria pulmonar y sus ramas. No se observan defectos de llene en el árbol arterial pulmonar compatibles con trombos. Tronco de la arteria pulmonar de 23 mm de diámetro. Cámaras cardiacas de tamaño conservado, con relación VD/VI < 1. Ateromatosis calcificada en aorta y troncos supraaórticos. No se observan linfonodos mediastínicos aumentados de tamaño. Superficies pleurales y pericardio sin alteraciones. Árbol traqueo-bronquial principal permeable. Pulmones sin imágenes de condensación. Atelectasias subsegmentarias bibasales posteriores. Nódulo sólido de 6 mm en segmento medial del lóbulo medio (imagen 121). Esqueleto torácico sin lesiones. Espondilosis dorsal.

Impresión:
Examen sin evidencias de tromboembolismo pulmonar. Atelectasias bibasales. Nódulo pulmonar del lóbulo medio de naturaleza indeterminada. Ateromatosis aortica.